TC de tórax

Hallazgos:
Árbol tráqueo-bronquial principal permeable. Grandes vasos mediastínicos de calibre normal. Como variante anatómica se observa arteria subclavia derecha aberrante retroesofágica. Pulmones bien insuflados, sin imágenes de condensación. Se observa significativa regresión de los nódulos pulmonares bilaterales presentes en examen previo, persistiendo algunas densidades lineales residuales. No se observa derrame pleural. No se observa linfonodos mediastínicos aumentados de tamaño. Corazón de tamaño normal.

Impresión:
Nódulos pulmonares bilaterales con significativa regresión respecto a examen previo.